Tomografía computada de tórax

Antecedentes clínicos:
Neumonía complicada por derrame pleural, sepsis de foco pulmonar.

Descripción de hallazgos:
Artefacto por movimiento respiratorio, que degrada la calidad de la imagen. Tráquea permeable. Secreciones ocluyendo el bronquio fuente derecho, sólo están permeables los bronquios para los segmentos apical y anterior del lóbulo superior y parte de los bronquios del lóbulo medio. El árbol traqueobronquial principal izquierdo está permeable. Extensa condensación y atelectasia que compromete casi la totalidad del lóbulo inferior derecho. Focos de condensación que comprometen parcialmente el lóbulo inferior izquierdo. Moderado neumotórax derecho. Leve derrame pleural bilateral. Tronco arterial pulmonar aumentado de calibre, mide 40 mm. Extensas calcificaciones en la aorta. Corazón de tamaño normal. Calcificaciones coronarias y el anillo mitral. No se observa adenopatías mediastínicas. Algunos linfonodos calcificados en el hilio izquierdo. Sonda enteral avanzada a abdomen. Leve cantidad de líquido libre peritoneal perihepático y periesplénico. Calcificaciones en el seno renal derecho. Gran imagen hipodensa de aspecto quístico en el riñón izquierdo de 7 cm. Mínimo enfisema de partes blandas en la pared torácica inferior derecha. No se observa lesiones óseas infiltrativas.

Impresión:
Hallazgos compatibles con neumonía en los lóbulos inferiores. Tapón mucoso en el bronquio fuente derecho. Moderado neumotórax derecho. Leve derrame pleural bilateral. Ateromatosis aortocoronaria. Dilatación del tronco de la arteria pulmonar.